Informe de TC de tórax

Descripción de hallazgos:
Tráquea y bronquios permeables, de calibre conservado. Enfisema pulmonar centrolobulillar, mayor en las regiones medias y superiores. Tenue aumento de atenuación en vidrio esmerilado basal, más evidente a derecha. No se observan focos de condensación ni nódulos sospechosos. No se observa derrame pleural. Grandes vasos del mediastino de trayecto y calibre conservado. Placas de calcio en la pared aórtica, troncos supraaórticos y arterias coronarias. Corazón de tamaño normal. Linfonodos hiliares y mediastínicos sin alteraciones. Pequeña hernia hiatal por deslizamiento. No se observa lesiones óseas destructivas.

Impresión:
Enfisema pulmonar. Arteriosclerosis aórtica y coronaria. Pequeña hernia hiatal.